Informe de TC de tórax
Hallazgos: Examen con artefacto de movimiento. Se logra adecuado contraste a nivel de arteria pulmonar y ramas segmentarias. No se observan defectos de llene sugerentes de trombos. Arteria pulmonar a nivel de la bifurcación de calibre normal. Cámaras cardiacas de tamaño normal, sin desviación de septo y con relación VD/VI menor a 1. pericardio sin alteraciones. Grandes vasos mediastínicos de trayecto y calibre normal. Árbol tráqueo-bronquial principal permeable. Pulmones hipo insuflados, no se observan imágenes de condensación ni nódulos sospechosos. Opacidades en vidrio esmerilado periféricas bilaterales que pueden estar dado por hipo ventilación. No se observa derrame pleural. No se observa linfonodos mediastínicos aumentados de tamaño. No se observan lesiones óseas destructivas.
Impresión: Examen sin evidencias de tromboembolismo pulmonar.